Hallazgos: Vía aérea principal permeable. No se observa focos de condensación. Persisten los pequeños nódulos bilaterales 3 mm, sin cambios significativos respecto a estudio previo. Mínimo enfisema paraseptal en el lóbulo superior izquierdo. Superficies pleurales y pericardio sin alteraciones. Corazón de tamaño normal. Grandes vasos mediastínicos de trayecto y calibre conservado. No se identifica linfonodos mediastínicos aumentados de tamaño. Presencia de tejido tímico en mediastino anterior, posiblemente hiperplasia. Esqueleto torácico sin lesiones infiltrativas. Acuñamiento de cuerpos vertebrales dorsales T3, T6 y T7. Cambios de aspecto cicatricial en partes blandas en la región dorsal superior derecha.
Impresión diagnóstica: Nódulos pulmonares bilaterales indeterminados, estables. Leve enfisema pulmonar. Acuñamiento de cuerpos vertebrales dorsales.